Tomografía computada de tórax

Hallazgos:
Árbol traqueo-bronquial principal permeable. No se observan focos de condensación. Nódulo calcificado apical derecho, mide 7 mm. No se identifican otros nódulos mayores de 5 mm. Moderado derrame pleural derecho asociado a atelectasia pasiva de gran parte del lóbulo inferior. No se observa engrosamiento pleural. Tampoco hay signos de neumotórax. Corazón aumentado de tamaño. Leve derrame pericárdico. No se observa engrosamiento del pericardio. Marcapasos pectoral izquierdo con electrodos ubicados en aurícula y ventrículo derechos. Catéter venoso derecho, con extremo ubicado del tercio medio de la vena subclavia ipsilateral. Calcificaciones coronarias y stents en arterias coronarias descendentes anterior y derecha. Grandes vasos mediastínicos de trayecto conservado. Aumento de diámetro de la arteria pulmonar, mide 22 mm, asociada a rectificación del septo interventricular y a mayor volumen de las cámaras derechas. No se observa adenopatías hiliares y mediastínicas. Fracturas de los arcos costales 2º y 6º arco anteriores derechos y del 2do al 8vo anteriores izquierdos, con signos de consolidación en evolución, ninguna desplazada. Discreto edema del tejido celular subcutáneo.

Impresión:
Moderado derrame pleural derecho asociado. Atelectasia pasiva del lóbulo inferior. Leve derrame pericárdico. Cardiomegalia. Catéter venoso derecho con extremo distal mal situado. Signos sugerentes de hipertensión pulmonar. Ateromatosis coronaria y stents coronarios. Fracturas costales según lo descrito, con signos de consolidación avanzada.